Antecedentes clínicos: Control hematoma esternales. Fractura esternal. Se dispone estudios previos para comparar, del 12 y 13 de noviembre de 2019.
Hallazgos: Vía aérea permeable. No se observan focos de condensación o nódulos mayores de 5 mm. Banda atelectásica en el segmento anterior del lóbulo superior derecho y parcial del lóbulo inferior izquierdo. El derrame pleural derecho ha aumentado de cuantía, siendo aún leve. Prácticamente se ha resuelto el mínimo derrame pleural izquierdo. No se observa neumotórax ni neumomediastino. Grandes vasos mediastínicos sin cambios. Corazón de tamaño normal. Adenopatía paracardiaca derecha de 8 mm, de similar tamaño que en estudio previo. No se identifican otros linfonodos aumentado de tamaño, Fractura conminuta del cuerpo del esternón con fragmentos óseos en su interior, asociada a colección retroesternal que muestra discreta disminución de tamaño, actualmente mide 45 x 23 x 56 mm, manteniendo su extensión hacia el plano muscular por anterior y contacta con el pericardio hacia posterior. La fractura del aspecto anterior de la tercera costilla izquierda muestra el desarrollo de pequeños puentes óseos y menor aumento de volumen de partes blandas adyacentes. Acuñamiento de los cuerpos vertebrales, sin cambios. Malformación arteriovenosa en el espesor del músculo serrato anterior izquierdo sin variación. Aorta torácica permeable de calibre normal. Resto del examen sin nuevos hallazgos.
Impresión: El hematoma asociado a la fractura esternal ha disminuido levemente de tamaño. Aumento del derrame pleural derecho, actualmente de leve cuantía.